TC de tórax
Descripción de hallazgos: Árbol traqueobronquial principal permeable, con leve engrosamiento bronquial y algunos tapones mucosos en bronquio subsegmentarios. Pequeños focos de condensación y vidrio esmerilado parcheados peribroncovasculares difusos, mayor en segmentos de ambos lóbulos superiores. Múltiples nódulos centrolobulillares y patrón árbol en brote que comprometen todos los lóbulos pulmonares, de distribución central. Engrosamiento intersticio septal liso bilateral. Atelectasias subsegmentaria de los segmentos basales de ambos lóbulos inferiores. Leve derrame pleural bilateral y pericárdico. Aorta torácica de calibre normal. Tronco de arteria pulmonar de 29 mm. Corazón de tamaño normal. Calcificaciones en arteria coronaria. Múltiples linfonodos mediastínicos y cervicales bajos subcentimétricos. Pequeñas adenopatías axilares y 15 mm, en cadenas mamarias bilaterales de 5 mm y pericardio frénica izquierda de 6 mm. No se observan otras adenopatías categóricas. Linfonodos calcificados en mediastino e hilio pulmonar derecho. No se observan lesiones óseas de aspecto agresivo. Bazo de tamaño aumentado con un mide 13 mm en su eje axial mayor. Cálculos calcificados del interior de la vesícula biliar de 11 mm. Escaso líquido peritoneal visible.
Impresión diagnóstica: Focos de condensación y rellene bronquiolar multifocal que probablemente corresponden a compromiso inflamatorio-infeccioso en evolución. Hemorragia alveolar impresiona menos probable. Engrosamiento intersticial que puede corresponder a fenómenos de congestión pulmonar sobreagregado. Leve derrame pleural bilateral y pericárdico. Ateromatosis aortocoronaria. Pequeña adenopatías axilares, pericardiofrénica y en cadenas mamarias, de carácter inespecífico. Esplenomegalia. Colelitiasis.